INFORME DE TC DE TÓRAX
HALLAZGOS: Artefacto de movimiento respiratorio que limita la interpretación de la imagen. Adecuada opacificación de la arteria pulmonar y sus ramas. Defecto de llene central en una rama subsegmentaria del segmento basal posterior del LID. Tronco de la arteria pulmonar de 25 mm de diámetro. Cámaras cardiacas aumentadas de tamaño, con relación VD/VI < 1. Ateromatosis coronaria. Grandes vasos mediastínicos de calibre que en todo habituales. Ateromatosis aórtica y de vasos supraaórticos. No se observan linfonodos mediastínicos aumentados de tamaño. Pericardio sin alteraciones. Derrame pleural bilateral de leve cuantía, algo mayor a derecha, asociado a atelectasias pasivas. Árbol traqueo-bronquial principal permeable. Pulmones poco insuflados, sin imágenes de condensación ni nódulos mayores de 6 mm. Esqueleto torácico sin lesiones infiltrativas evidentes.
IMPRESIÓN DIAGNÓSTICA: Dudoso tromboembolismo pulmonar en rama subsegmentaria del lóbulo inferior derecho, sin signos de sobrecarga del VD. Derrame pleural bilateral de leve cuantía. Cardiomegalia. Ateromatosis aorto-coronaria y de vasos supraaórticos.